Tomografía computada de tórax
Antecedentes: Neoplasia papilar de tiroides operado.
Descripción de hallazgos: Tráquea y bronquios permeables: leve engrosamiento de paredes bronquiales. Parénquima: atelectasia en los segmentos basales del lóbulo inferior y de la língula, asociado a ascenso diafragmático. Quiste del espacio aéreo en el lóbulo superior izquierdo. No se identifican nódulos sospechosos. Pleura normal. Aorta de trayecto y calibre normal. Arteria pulmonar de calibre conservado. Corazón normal. Linfonodos mediastínicos e hiliares normales. Esófago sin alteraciones. Estructura ósea: Leves cambios degenerativos de columna. Pared torácica: Aumento difuso densidad en la región tiroidea con pérdida de definición de los planos adiposo y muscular, menor que en estudio previo. No se identifican evidentes colecciones.
Impresión: Cambios inflamatorios cervicales inferiores de menor magnitud que en estudio previo. Sin hallazgos sugerentes de diseminación torácica. Ascenso diafragmático izquierdo y atelectasia pasiva secundaria.